INFORME DE TC DE TÓRAX

ANTECEDENTES:
Obstrucción intestinal operada. Elevación de parámetros inflamatorios.

HALLAZGOS:
En el territorio vascular pulmonar no se observan defectos de llene que sugieran tromboembolismo. El tronco de arteria pulmonar es de calibre normal. Corazón de tamaño normal. Aorta torácica trayecto y calibre conservado con placas de ateroma en el cayado y aorta descendente. No se observan adenopatías mediastínicas o hiliares. Tráquea y bronquios permeables, de calibre normal. Bandas atelectásicas gruesas en el lóbulo inferior derecho. Leve derrame pleural bilateral que ocupa las regiones posteriores. Atelectasia pasiva del parénquima pulmonar adyacente. Escasa cantidad de gas en el mediastino. No se observan lesiones óseas.

IMPRESIÓN:
Examen sin hallazgos sugerentes de compromiso infeccioso en el tórax o TEP. Leve derrame pleural bilateral. Atelectasias basales derechas.